Hallazgos:
Árbol tráqueo-bronquial principal permeable. Traqueomegalia, mide 35mm de diámetro. Dilatación bronquial y bronquielectasias, asociado a impactación mucosa y bronquiolitos. El de mayor tamaño de 10mm en segmento superior del lóbulo inferior derecho. Focos de relleno alveolar, nódulos centrolobulillares bilaterales y en disposición en árbol en brote bibasal, mayor a derecha. Bandas parenquimatosas y atelectasias subsegmentarias en ambos ápices pulmonares, mayor a derecha de aspecto cicatricial. Grandes vasos mediastínicos de trayecto y calibre normal. Ateromatosis cálcica del arco aórtico. Pulmones bien insuflados, sin imágenes de condensación ni nódulos. No se observa derrame pleural. No se observa linfonodos mediastínicos aumentados de tamaño. Corazón de tamaño normal. Ateromatosis coronaria. Leve dilatación esofágica. Acuñamiento anterior de T11. Colecistolitiasis de hasta 12mm.

Impresión:
Focos de relleno alveolar bibasales, que impresiona de causa inflamatoria-infecciosa. Traqueomegalia. Cambios cicatriciales apicales bilaterales. Correlacionar con antecedentes. Ateromatosis cálcica del arco aórtico y de arterias coronarias. Acuñamiento anterior de T11.